TOMOGRAFÍA COMPUTADA DE TÓRAX

HALLAZGOS:
Árbol traqueobronquial principal permeable. Escasa secreción mucosa traqueal inferior. Engrosamiento parietal bronquial difuso. No se observa foco de condensación ni nódulos sospechosos. Enfisema paraseptal y centrolobulillar apical leve. Superficies pleurales y pericárdica sin alteraciones. Corazón de tamaño aumentado a expensas de crecimiento auricular y ventricular izquierdo. El VI presenta adelgazamiento e hipodensidad en la región apical. Stent en arteria coronaria DA. Grandes vasos mediastínicos de calibre conservado, con placas de ateroma hipodensas de superficie irregular en aorta descendente y en el origen de la arteria subclavia izquierda. No se observa linfonodos mediastínicos o hiliares mayores de 10 mm. Esqueleto óseo sin lesiones de aspecto traumático o infiltrativo.

IMPRESIÓN:
Sin evidencia de diseminación secundaria en el tórax. Enfisema pulmonar leve. Cardiomegalia y secuela isquémica apical del VI. Ateromatosis aórtica y de troncos supraaórticos.